TC de tórax

Descripción de hallazgos:
Tráquea y bronquios principales permeables. Parénquima pulmonar de volumen normal, sin foco de condensación, nódulos o masas sospechosos. Persisten los linfonodos cisurales a derecha, y nódulo de 2 mm de aspecto calcificado en la língula (imagen 201). No observo opacidades pulmonares nuevas. Reservorio subcutáneo en pared torácica superior derecha, con extremo de catéter en la unión cavo atrial. Corazón y vasos del mediastino de calibre y configuración normales. No hay linfoadenopatías hiliares o mediastínicas. Calcificación leve de aorta torácica y troncos supraaórticos. No hay alteración de la pleura, ni pericardio. En el esqueleto torácico no se ven lesiones destructivas.

Impresión:
Sin evidencia de diseminación torácica. Pequeños nódulos pulmonares de aspecto benignos, estables. Discreta ateromatosis aórtica.